TC de tórax
Hallazgos: Vía aérea central principal permeable. Opacidades en vidrio esmerilado bilaterales en todos los lóbulos, con distribución predominante periférica y hacia las bases, algo mayores a derecha. Pequeño focos de relleno alveolar en el aspecto posterior de los lóbulos inferiores. No identifico nódulos pulmonares sospechosos. Corazón con signos de crecimiento de cavidades izquierdas. Calcificaciones coronarias y stent en DA. Tronco de la arteria pulmonar de calibre conservado, mide 28 mm. Aorta torácica con algunas calcificaciones del arco. Superficies pleurales y pericardio sin alteraciones. No identifico linfonodos mediastínicos mayores de 10 mm. Tenues calcificaciones en algunos linfonodos paratraqueales e hiliares. Esqueleto torácico sin lesiones agresivas.
Impresión: Hallazgos altamente sugerentes de neumonía covid 19. Enfermedad ateromatosa de vasos coronarios. Signos de crecimiento de cavidades cardíacas izquierdas. Ateromatosis aórtica.